INFORME DE TC DE TÓRAX

DESCRIPCIÓN DE HALLAZGOS:
Tráquea y bronquios principales permeables. No se observa focos de condensación. Persisten atelectasias subsegmentarias en língula, lóbulo medio y lóbulo inferior izquierdo. Opacidad pulmonar focal de 15 mm asociada a dilatación bronquiolar en el segmento posterior del lóbulo superior derecho y pequeños nódulos pulmonares del segmento anterior del lóbulo superior derecho y el segmento anterior del lóbulo superior izquierdo sin cambios (imágenes 218, 145 y 239). No se observa nuevos nódulos pulmonares. Engrosamiento pleural basal izquierdo con leve derrame pleural y clips metálicos sin cambios significativos. Sin derrame pleural derecho ni derrame pericárdico. Corazón de tamaño normal. Calcificaciones coronarias. Grandes vasos mediastínicos de calibre y trayecto normales. Placa de ateroma calcificada en aorta. No se observa linfonodos mediastínicos mayores a 10 mm. Linfonodo hiliar izquierdo de 8 mm, mayor que en examen previo. No se observa lesiones óseas destructivas. Catéter central con reservorio en hemitórax superior derecho y extremo distal en aurícula derecha.

IMPRESIÓN:
Opacidad pulmonar focal derecha, pequeños nódulos pulmonares bilaterales, engrosamiento pleural basal y leve derrame pleural a izquierda sin cambios significativos. Linfonodos hiliares izquierdos de leve mayor tamaño. Ateromatosis aórtica y coronaria.